Informe de TC de tórax

Descripción de hallazgos:
Tráquea y bronquios principales permeables. No se identifican imágenes de condensación. Resolución de las opacidades en vidrio esmerilado peribroncovasculares en el lóbulo superior derecho y lóbulo medio. Pequeño nódulo de 2 mm en segmento posterior del lóbulo superior derecho (imagen 176) parcialmente visualizado en estudio previo, sin cambio significativo tamaño. No han aparecido nuevos nódulos pulmonares. Nódulo calcificado de 4 mm en lóbulo superior derecho, benigno. Grandes vasos mediastínicos de calibre y trayecto conservados. Superficies pleurales y pericardio sin alteraciones. Corazón de tamaño normal. Calcificaciones en vasos coronarios. No se observan linfonodos mediastínicos ni axilares mayores 10 mm. Discreto aumento de tamaño de un linfonodo paratraqueal superior izquierdo (antes de 7 mm y en control actual mide 9 mm). Algunos linfonodos paracardíacos de hasta 4 mm, sin cambios. Esqueleto torácico sin lesiones de aspecto destructivo ni infiltrativo evidentes.

Impresión:
Pequeño nódulo pulmonar derecho indeterminado, estable en tamaño. Discreto aumento de tamaño de un linfonodo paratraqueal superior izquierdo. Ateromatosis de vasos coronarios. Han desaparecido las opacidades en vidrio esmerilado peribroncovasculares del pulmón derecho, las que posiblemente correspondían a compromiso inflamatorio infeccioso.